DESCRIPCIÓN DE HALLAZGOS: Artefacto de movimiento. Árbol tráqueo-bronquial principal permeable. Pulmones hipoinsuflados. Atelectasia pasiva en los segmentos basales de los lóbulos inferiores. Bandas atelectásicas en lóbulo superior izquierdo y segmentos superiores de los lóbulos inferiores. Leve derrame pleural bilateral, algo mayor a derecha. Grandes vasos mediastínicos de trayecto y calibre normales. No se observa linfonodos mediastínicos aumentados de tamaño. Corazón de tamaño normal. Moderado derrame pericárdico.
IMPRESIÓN: Atelectasias bibasales. Leve derrame pleural bilateral y derrame pericárdico.